Descripción de hallazgos: Árbol traqueo-bronquial principal permeable. Pulmones adecuadamente insuflados, sin imágenes de condensación ni nódulos. Atelectasias bibasales.. Pericardio sin alteraciones. Corazón aumentado de tamaño. Grandes vasos mediastínicos de trayecto normal. La aorta ascendente mide 41 mm y la descendente 27 mm. el tronco de la arteria pulmonar mide 28 mm. Se observan algunas placas de ateroma calcificadas en aorta ascendente y descendente. Múltiples adenopatías preverterbrales, paratraqueales superior e inferior derecha, subaorticas y subcarinales, de hasta 14 mm. Herniacion de fondo y parte del cuerpo gástrico intratoracico. Esqueleto torácico sin lesiones.
Impresión diagnóstica: Atelectasia parcial de ambos lóbulos inferiores. Adenopatías mediastinicas en los lugares descritos, de aspecto inflamatorio. Cardiomegalia. Leve dilatación de la aorta torácica. Ateroesclerosis de aorta torácica. Hernia hiatal de fondo y parte del cuerpo gástrico.